Tomografía computada de tórax

Antecedentes:
Cardiopatía coronaria, enfermedad severa de tres vasos, enfermedad arterial extremidades inferiores, stent en arteria ilíaca.

Hallazgos:
Vía aérea principal permeable. No se observa focos de condensación ni nódulos pulmonares sospechosos. Bandas atelectásicas basales izquierdas. No se observa derrame pleural. Hernias diafragmáticas posteriores, con contenido adiposo. Grandes vasos mediastínicos de calibre conservado. Calcificaciones parietales aórticas, con escaso compromiso de la aorta ascendente. También hay algunas calcificaciones en el segmento proximal de los troncos supraaórticos. Corazón de tamaño conservado. Extensas calcificaciones en arterias coronarias. No se observa derrame pericárdico. Discreta elevación del hemidiafragma derecho. Pequeña hernia hiatal por deslizamiento. No se observa adenopatías mediastínicas. Nódulo hipodenso tiroideo derecho de 10 mm. Leve disminución de altura la plataforma superior del noveno cuerpo vertebral dorsal.

Impresión:
Ateromatosis aortocoronaria. Hernia hiatal. Leve acuñamiento vertebral dorsal inferior.